TC de tórax
Hallazgos: Vía aérea principal permeable. Tubo traqueal en posición alta, a 8,3 cm de la carina. Derrame pleural bilateral moderado, mayor a derecha, sin signos de loculación. Atelectasia parcial de los lóbulos inferiores y del segmento posterior del lóbulo superior derecho. Vidrio esmerilado bilateral perihiliar, de predominio basal, asociado pequeños focos de relleno alveolar peribroncovasculares en el lóbulo superior derecho e imágenes nodulares centrolobulillares en el segmento lateral del lóbulo medio. No se observa neumotórax. Grandes vasos mediastínicos de calibre conservado. Calcificaciones parietales aórticas. Corazón de tamaño normal. No se observa derrame pericárdico. Imagen con densidad metálica en relación al plano valvular mitral. Linfonodos mediastínicos derechos de hasta 13 mm a nivel paratraqueal inferior derecho. Catéter epicutáneo derecho con extremo en vena cava superior y catéteres yugulares internos derechos con extremos en vena cava superior. Alambres de esternotomía continuos. Sonda enteral con extremo distal en el tercio distal del esófago. Sin lesiones óseas de carácter agresivo. Masas con densidad de tejido adiposo intermusculares dorsales superiores bilaterales, con aparente fina cápsula, bien delimitadas, de aproximadamente 6,5 cm a derecha y 5,2 cm a izquierda.
Impresión diagnóstica: Focos de relleno alveolar derechos y vidrio esmerilado bilateral, que pueden ser origen inflamatorio. Moderado derrame pleural bilateral, mayor a derecha. Pequeñas adenopatías mediastínicas derechas. Ateromatosis aórtica. Lesiones de estirpe lipomatosa intramusculares dorsales superiores. Tubo traqueal en posición alta y sonda enteral con extremo distal esofágico.